Tomografía computada de tórax
Antecedentes clínicos: Síndrome febril en estudio. Nódulo pulmonar derecho. Vómitos, diarrea.
Hallazgos: Examen limitado por artefacto movimiento. Tráquea y bronquios principales permeables. Pulmones hipoinsuflados. Bandas parenquimatosas apicales bilaterales asociado a bronquiectasias, de aspecto cicatricial. Nódulos pulmonares bilaterales, algunos de ellos calcificados, de distribución al azar, el de mayor tamaño en el segmento posterior del lóbulo inferior derecho de 2,1 centímetros de diámetro. Pequeños focos de relleno alveolar y áreas de vidrio esmerilado en este mismo segmento. Leve enfisema centrolobulillar. Derrame pleural laminar derecho. Pericardio sin alteraciones. Algunas lesiones parenquimatosas de aspecto quístico bilaterales, inespecíficas. Principales vasos mediastínicos de calibre y trayecto conservado. Ateromatosis del arco aórtico. Corazón de tamaño normal. Adenopatía hiliar izquierda de 15 mm de diámetro menor. Numerosas lesiones óseas escleróticas de aspecto secundario en prácticamente todo el esqueleto óseo.
Impresión: Nódulos pulmonares bilaterales, algunos de ellos calcificados y lesiones escleróticas óseas que impresionan corresponder a metástasis. Áreas de vidrio esmerilado y pequeños focos de relleno alveolar en el LID de aspecto inflamatorio infeccioso. Bandas parenquimatosas y bronquiectasias apicales bilaterales, de aspecto secuelar.